Hallazgos: Adecuado contraste de la arteria pulmonar y sus ramas, dilatación y defecto de llenado central en la arteria pulmonar izquierda distal, con extensión a rama lobar inferior, todas las ramas segmentarias del lóbulo inferior, língula y rama apicoposterior del lóbulo superior, compatible con trombo. Tronco arterial pulmonar de calibre conservado, mide 30 mm. Aorta permeable y de calibre conservado, con algunas placas de ateroma calcificadas en el arco y en el origen de los troncos supraaórticos. Corazón de tamaño normal, no se observa derrame pericárdico. Extensas calcificaciones en arterias coronarias. Extremo de catéter en aurícula derecha. Leve derrame pleural derecho. No se observaron adenopatías. Catéter central periférico derecho con extremo distal en vena braquiocefálica derecha. Ascenso de la cúpula frénica derecha. Vía aérea principal permeable. No se observa focos de condensación ni nódulos pulmonares de carácter sospechoso. Sin lesiones óseas de carácter agresivo. Osteopenia difusa.
Impresión: Tromboembolismo pulmonar central izquierdo de aspecto agudo, sin signos de sobrecarga ventricular derecha. Ateromatosis aortocoronaria. Leve derrame pleural derecho.